TC de tórax

Hallazgos:
Árbol traqueo-bronquial principal permeable. Secreciones en el lumen traqueal. Bronquiectasias cilíndricas en el lóbulo inferior izquierdo y segmento anterior del lóbulo superior izquierdo. Derrame pleural moderado a derecha de similar cuantía respecto a estudio previo y leve a izquierda, de menor cuantía, sin signos de loculación, asociados a condensación y atelectasia lobar inferior derecha y de los segmentos basales del lóbulo inferior izquierdo. Han disminuido significativamente las opacidades en vidrio esmerilado confluentes de los lóbulos superiores. Atelectasias subsegmentarias en língula y lóbulo medio. Corazón de tamaño normal. No se observa derrame pericárdico. Grandes vasos mediastínicos de calibre y trayecto normales. No se observan linfonodos mediastínicos aumentados de tamaño. Sonda enteral transcurriendo por esófago, con su extremo distal en abdomen. Material de osteosíntesis toracolumbar. Catéter yugular izquierdo con extremo distal en vena cava superior.

Impresión diagnóstica:
Derrame pleural bilateral, moderado a derecha y leve a izquierda. Condensación y atelectasia lobar inferior derecha y atelectasia parcial del LII.